DESCRIPCIÓN DE HALLAZGOS: Árbol traqueo-bronquial principal permeable. Leve engrosamiento de paredes bronquiales y bronquiolares con escasas imágenes de impactación mucosa. Escasas dilataciones bronquiales. Persisten opacidades nodulares periféricas centrolobulillares, algunas con morfología de árbol en brote. Han disminuido algunos focos de en vidrio esmerilado relleno alveolar. Un nódulo de mayor tamaño (7 mm) del lóbulo inferior izquierdo no presenta cambios, de aspecto benigno con gruesa calcificación en su espesor (imagen 232). Otros nódulos más pequeños también sin variaciones. No han aparecido focos de condensación. Superficies pleurales normales. Corazón y grandes vasos sin cambios. Enfermedad degenerativa valvular aórtica. No se observan adenopatías mediastínicas o hiliares. Linfonodo hiliar derecho prominente, sin cambios. Estructura ósea sin lesiones destructivas o infiltrativas. Adenopatía axilar izquierda de 19 mm en el eje mayor que no estaba presente previamente.
IMPRESIÓN: Adenopatía axilar izquierda. Persisten signos inflamatorios de la vía aérea central y distal. Disminución de focos de relleno alveolar y vidrio esmerilado bilaterales. Pequeños nódulos pulmonares sin cambios.